Hallazgos:
Árbol traqueo bronquial principal permeable. Pulmones adecuadamente insuflados, sin imágenes de condensación ni áreas de vidrio esmerilado. Nódulo pulmonar subpleural ovalado de 5 mm en segmento lateral del lóbulo medio (imagen 164), con características de linfonodo intrapulmonar. No se observa nódulos de carácter sospechoso. Superficies pleurales y pericardio sin alteraciones. Corazón de tamaño normal. Grandes vasos mediastínicos de trayecto y calibre normales. No se observa adenopatías. Esqueleto torácico sin lesiones traumáticas o destructivas, pequeñas calcificaciones intervertebrales anteriores multisegmentarias. Disminución difusa de la densidad hepática.

Impresión:
Sin evidencias de neumonía. Esteatosis hepática difusa.